Informe de TC de tórax

Hallazgos:
Árbol tráqueo-bronquial principal permeable. Grandes vasos mediastínicos de trayecto y calibre normal. Aorta ascendente de 32 mm de diámetro. Aorta descendente de 23 mm de diámetro. Tronco arteria pulmonar de 20 de diámetro. Nódulo tiroídeo hipodenso de 8 mm en el lóbulo tiroídeo derecho. Pulmones bien insuflados, sin imágenes de condensación. Nódulo de 3 mm en el segmento lateral del LM (imagen 80). Banda lineal de aspecto residual en ambas bases. No se observa derrame pleural. No se observan linfonodos mediastínicos aumentados de tamaño. Corazón de tamaño normal.

Impresión:
Nódulo tiroídeo. Nódulo de carácter indeterminado en el segmento lateral del LM.